Tomografía computada de tórax
Antecedentes clínicos: Bronquiectasias.
Hallazgos: Densidades lineales en el segmento posterior del lóbulo superior derecho, con algunas calcificaciones puntiformes y distorsión del parénquima adyacente. Se asocian a bronquiectasias cilíndricas y varicosas en este segmento, una de ellas con impactación mucosa de su lumen. Nódulo sólido de 4 mm de diámetro en el segmento basal posterior del lóbulo inferior derecho (imagen 213). Tráquea y bronquios principales permeables. Estructuras vasculares mediastínicas de trayecto y calibre normales. Numerosos placas calcificadas en las paredes aórticas. Corazón de tamaño normal. Pericardio fino.
Impresión: Lesión de aspecto cicatricial en el lóbulo superior derecho asociada a bronquiectasias. Nódulo sólido de naturaleza indeterminada en el lóbulo inferior derecho. Ateromatosis aórtica.